TC de tórax

Hallazgos:
Árbol traqueo bronquial principal permeable. No se observa foco de condensación ni nódulos pulmonares. No se observa derrame pleural. No se observa linfonodos mediastínicos aumentados de tamaño. Cámaras cardiacas de tamaño normal. Estructuras vasculares mediastínicas sin alteraciones.

Impresión:
Examen sin hallazgos de diseminación intratorácica de su enfermedad de base.